TOMOGRAFÍA COMPUTADA DE TÓRAX

DESCRIPCIÓN DE HALLAZGOS:
Examen limitado en visualización por artefacto de movimiento. Árbol traqueo-bronquial principal permeable. Pulmones hipoinsuflados, con imágenes relleno alveolar asociado a broncograma aéreo, de predominio en ambos lóbulos inferiores. Atelectasia en los cadenas mayor a izquierda. Leve derrame pleural bilateral, mayor a izquierda, con engrosamiento pleural asociado en este lado. Corazón de tamaño aumentado. Pericardio sin alteraciones. Tronco de la arteria pulmonar dilatado, mide 33 mm. Drenaje venoso anómalo del lóbulo superior izquierdo el cual drena en la vena cava superior. Ateromatosis cálcica del arco aórtico, aorta descendente, arterias coronarias derechas e izquierdas, tronco braquiocefálico derecho y nacimiento de carótida común izquierda. Linfonodo mediastínico subcarinal calcificado. No se observan linfonodos mediastínicos aumentados de tamaño. Cambios degenerativos en columna dorsal. Incidentalmente se observa adelgazamiento parenquimatoso y litiasis de ambos riñones. Leve cantidad de líquido libre perihepático.

IMPRESIÓN:
Condensaciones bibasales asociada a leve derrame pleural bilateral, en el contexto de patología infecciosa-inflamatoria. Drenaje venoso anómalo de venas pulmonares del lóbulo superior izquierdo. Cardiomegalia. Aumento de calibre del tronco de la arteria pulmonar. Ateromatosis aórtica, arterias coronarias y vasos supraaórticos.